Hallazgos: Adecuado contraste a nivel de arteria pulmonar y ramas segmentarias. Defectos de llene compatibles de trombos en ramas arteriales segmentarias y subsegmentarias basales del lóbulo inferior izquierdo. Arteria pulmonar de calibre normal, mide 23 mm en el tronco. Cámaras cardiacas de tamaño normal, sin desviación de septo y con relación VD/VI menor a 1. Aorta de calibre y trayecto normales, con algunas placas de ateroma parcialmente calcificadas parietales aórticas y en troncos supraaórticos. Linfonodos mediastínicos de tamaño normal. Linfonodos hiliares bilaterales levemente aumentados de tamaño. Árbol tráqueo-bronquial principal permeable. Tubo endotraqueal a 54 mm de la carina. Foco de condensación que compromete gran parte del lóbulo inferior derecho. Pequeños focos de relleno alveolar periféricos en el lóbulo inferior izquierdo. Neumotórax derecho de moderada cuantía. No se observa derrame pleural. Nódulos hipodensos tiroídeos bilaterales, el mayor a izquierda de 10 mm y uno de ellos parcialmente calcificado a derecha de 5 mm. Línea venosa yugular derecha, con extremo insinuado en vena cava superior.
Impresión: Tromboembolismo pulmonar multisegmentario del lóbulo inferior izquierdo sin signos de sobrecarga ventricular derecha. Neumotórax derecho de moderada cuantía. Foco de condensación del lóbulo inferior derecho y pequeños focos de relleno alveolar del lóbulo inferior izquierdo. Ateromatosis cálcica aórtica y de troncos supraaórticos. Nódulos tiroídeos bilaterales.